Informe de TC de tórax

Hallazgos:
Examen técnicamente adecuado, con opacificación apropiada de la arteria pulmonar y sus ramas. Se observan defectos de llenado centrales y netos en la circulación arterial pulmonar bilateral compatibles con trombos agudos. Se ubican en rama segmentaria anterior del LSD, y ramas subsegmentarias lateral del LM, basal posterior del LID, anterior del LSI y lingular inferior. Grandes vasos mediastínicos de calibre normal. Tronco de la arteria pulmonar mide 20 mm de diámetro. Cámaras cardiacas de tamaño conservado, con relación VD/VI < 1. Árbol traqueo-bronquial principal permeable. Algunos tapones mucosos en la vía aérea distal. Pulmones sin imágenes de condensación ni nódulos de aspecto sospechoso. Nódulos de hasta 3 mm apical derecho (imagen 97) y anteriores de LSI (imágenes 137 y 156), presuntamente benignos. Atelectasias subsegmentarias en lóbulo inferior izquierdo. No se observa derrame pleural ni pericérdico. Tampoco se identifican linfonodos mediastínicos aumentados de tamaño. Esqueleto torácico sin lesiones de aspecto agresivo.

Impresión:
Tromboembolismo pulmonar segmentario del lóbulo superior derecho y subsegmentario bilateral, de aspecto agudo y sin signos de sobrecarga derecha.